TC de tórax

Descripción de hallazgos:
Examen limitado por artefacto de movimiento. En estas condiciones: Vía aérea principal permeable. Pequeña atelectasia subsegmentaria lingular inferior. No se observa focos de condensación ni nódulos pulmonares mayores de 6 mm. Placas pleurales calcificadas bilaterales. No se observa derrame pleural. Corazón aumentado de tamaño. Leve derrame pericárdico. Grandes vasos mediastínicos de calibre y trayecto normales. Ateromatosis calcificada aórtica. Linfonodos hiliares izquierdos calcificados. No se identifica linfonodos mediastínicos aumentados de tamaño. Esqueleto torácico sin evidencia de lesiones traumáticas o infiltrativas. Quistes hepáticos de hasta 22 mm.

Impresión diagnóstica:
Placas pleurales calcificadas posiblemente secundarias a enfermedad pleural por asbesto. Leve derrame pericárdico. Ateromatosis aórtica.